TOMOGRAFÍA COMPUTADA DE TÓRAX

HALLAZGOS:
En el terrritorio vascular pulmonar no se observan defectos de llene que sugieran un tromboembolismo. El tronco de la arteria pulmonar mide 3 cm. La relación venrículo derecho-ventrículo izquierdo es menor de 1. Engrosamiento bronquial en las regiones centrales de ambos pulmones que sugiera algun grado de edema intersticial. Leve a moderado derrame pleural bilateral, asociado a condensacion atelectásica en los lóbulo inferiores. No se observan nódulos pulmonares. Calcificaciones parietales aóricas y en las arterias coronarias. Linfonodos hiliares y mediastínicos normles.

IMPRESIÓN DIAGNÓSTICA:
Examen negativo para tromboembolismo pulmonar. Derrame pleural bilateral, asociado a condensación atelectásica en los lóbulos inferiores. Engrosamiento bronquial bilateral que pudiera ser secundario a edema intersticial. Ateromatosis aórtica y de arterias coronarias.